TC de tórax

Antecedentes clínicos de nódulo pulmonar en el 2015. Ca de endometrio. Se dispone de exámenes previos para comparar, el más reciente corresponde a tomografía computada previa del 2 de diciembre del 2017. Hallazgos. Tráquea y bronquios de calibre normal, permeables. Persiste un nódulo en el lóbulo medio de 5 mm ( imagen 168), sin variación. No se han agregado nuevas lesiones nodulares pulmonares ni áreas de condensación. Persiste leve engrosamiento intersticial reticular periférico y peribroncovascular bibasal, que no ha variado respecto del control previo. No hay evidencias de derrame pleural. Corazón sin cambios. Arteria pulmonar de calibre normal. Aorta con pequeñas placas de ateroma en el cayado. Tronco vasculares supraaórticos elongados. Linfonodos hiliares y mediastínicos de tamaño normal. Pequeña hernia hiatal. Esófago no dilatado. No se han agregado lesiones óseas destructivas.

Impresión:
Nódulo pulmonar en lóbulo medio con comportamiento benigno, estable desde el 2015. Persiste leve retículo pulmonar bilateral en ambas bases de carácter inespecífico, que no ha variado respecto del examen previo. No hay variaciones significativas respecto del control previo.